Informe de TC de tórax
Descripción de hallazgos: Cambios cicatriciales leves en el lóbulo superior derecho. Engrosamiento bronquial y leve aumento atenuación en vidrio esmerilado peribronquial en segmentos basales del lóbulo inferior derecho, con aspecto de cambios inflamatorios. No se observan focos de condensación ni nódulos sospechosos. Quistes enfisematosos bilaterales aislados. No se observan signos de atrapamiento aéreo. Banda atelectásica de la língula. Superficies pleurales normales, sin derrame. Grandes vasos del mediastino de trayecto y calibre normal. Placas de ateroma en la pared aórtica. No se observan hallazgos sugerentes tromboembolismo pulmonar. Corazón de tamaño normal. No se observan linfonodos hiliares o mediastínicos aumentados de tamaño. Aerobilia. No se identifican lesiones óseas.
Impresión: Leves cambios cicatricial en el lóbulo superior derecho. Signos inflamatorios bronquiales y peribronquiales basales derechos. Aterosclerosis aórtica.